Tomografía computada de tórax

Hallazgos:
Discreta dilatación del tronco de la arteria pulmonar. No se observa defecto de llene sugerente de trombo. Discreto aumento de grosor del miocardio a nivel del septo. Imagen aislada de enfisema centrolobulillar en el lóbulo superior izquierdo. Nódulo de 5 mm de diámetro en el segmento apical del lóbulo superior derecho. En el lóbulo superior izquierdo se identifica al menos cuatro pequeños nódulos pulmonares sólidos no mayores de 2 a 3 mm de diámetro. Aorta elongada con placas calcificadas en sus paredes.

Impresión diagnóstica:
Examen negativo para tromboembolismo pulmonar. Pequeños nódulos pulmonares de naturaleza indeterminada.